Tomografía computada de tórax
Hallazgos: Árbol traqueo-bronquial principal permeable. No se observa imágenes de condensación Nódulo de 3 mm en el segmento anterior del lóbulo superior derecho (imagen 104). No se observan otros nódulos pulmonares. Superficies pleurales y pericardio sin alteraciones. Corazón de tamaño normal. Grandes vasos mediastínicos de calibre y trayecto conservado. Linfonodos mediastínicos superiores prominentes, menores de 10 mm. ganglio axilar derecho aumentado de tamaño, mide 11 mm. Esqueleto torácico sin lesiones traumáticas ni infiltrativas evidentes. Espondilosis dorsal leve.
Impresión: Nódulo pulmonar derecho de aspecto indeterminado. Leve aumento de tamaño de ganglio axilar derecho.